TC DE TÓRAX

DESCRIPCIÓN DE HALLAZGOS:
Al comparar con estudio previo del 26 de enero, ha disminuido el tamaño de la colección pleural izquierda, mide actualmente 5 x 1,9 cm. en los diámetros del eje axial. Persiste el engrosamiento pleural y ocupación del espacio aéreo en la región lateral e inferior del hemitórax izquierdo adyacente al empiema. Engrosamiento pleural. No se observan colecciones de la pared torácica. En el hemitórax derecho no se observan alteraciones. Grandes vasos del corazón sin variaciones. No se observa linfonodos mediastínicos o hiliares aumentados de tamaño.